TC DE TÓRAX
DESCRIPCIÓN DE HALLAZGOS: Árbol traqueo-bronquial principal permeable. No se observa focos de condensación. ni nódulos pulmonares sospechosos. Al patrón intersticial pulmonar bilateral, caracterizado por retículo de distribución periférica, asociado a bronquiolectasias por tracción, se ha cambiado áreas de vidrio esmerilado en el los segmentos ápico posterior del lóbulo superior y superior del lóbulo inferior. Quistes pulmonares periféricos en el segmento superior del lóbulo inferior y en el segmento anterior del lóbulo superior derecho. No se observa derrame pleural. El tronco de la arteria pulmonar actualmente mide 34 mm. Calcificaciones parietales aórticas, en troncos supraaórticos y en arterias coronarias sin cambios. Corazón de tamaño normal. No se observa derrame pericárdico. Linfonodos mediastínicos paratraqueales inferiores bilaterales, subaórticos e hiliares bilaterales, aumentado de tamaño, el que antes medía 20 mm actualmente mide 25 mm. Esqueleto torácico sin cambios respecto estudio previo. Pequeña hernia hiatal por deslizamiento, sin cambios.
IMPRESIÓN: Enfermedad pulmonar intersticial difusa con fibrosis, con patrón consistente con UIP, estable. El vidrio esmerilado de los segmentos superior del lóbulo inferior y anterior del lóbulo superior derecho pueden estar en contexto inflamatorio - Infeccioso. Se ha delgado nuevo quiste pulmonar periférico derecho. Discreto aumento de tamaño de las adenopatías mediastínicas e hiliares bilaterales. Leve aumento del diámetro del tronco pulmonar.